Tomografía computada de tórax

Hallazgos:
Examen técnicamente adecuado, con buena opacificación de la arteria pulmonar y sus ramas. No se observan defectos de llene en el árbol arterial pulmonar compatibles con trombos. Tronco de la arteria pulmonar de 21 mm de diámetro. Cámaras cardiacas de tamaño conservado, con relación VD/VI < 1. Grandes vasos mediastínicos de calibre y trayecto normales. Ateromatosis cálcica del arco aórtico. No se observan linfonodos mediastínicos aumentados de tamaño. Superficies pleurales y pericardio sin alteraciones. Árbol traqueo-bronquial principal permeable. Se han sumado algunos focos en vidrio esmerilado y los focos preexistentes se han contraído y aumentado su densidad, con aparición de bronquios dilatados, lo que sugiere organización. Atelectasias lineales en ambos lóbulos inferiores.

Impresión:
Examen sin evidencias de tromboembolismo pulmonar. Discreto aumento del compromiso pulmonar, con aparición de algunos signos de organización.